Informe de TC de tórax

Hallazgos:
Árbol tráqueo-bronquial principal permeable. Grandes vasos mediastínicos de trayecto y calibre normal. Pulmones bien insuflados, sin sombras de condensación. Nódulo de 3 mm de diámetro en segmento lateral basal del lóbulo inferior derecho y nódulo de 4 mm de diámetro en segmento anterior del lóbulo superior izquierdo. En análisis retrospectivo, estos ya estaban presentes en examen anterior y no presentan cambios. Linea atelectásica en segmento posterior basal del lóbulo inferior izquierdo, mas pequeña que en examen anterior. No se observa derrame pleural. No se observa linfonodos mediastínicos aumentados de tamaño. Corazón de tamaño normal. Espondilosis dorsal Esófago dilatado, con nivel hidroaéreo

Impresión:
Dos nódulos en segmentos descritos de naturaleza indeterminada, sin cambios respecto a examen previo.